TOMOGRAFÍA COMPUTADA DE TÓRAX
HALLAZGOS: Tubo traqueal bien situado. Pulmones hipoinsuflados. Focos de condensación en ambos lóbulos inferiores que comprometen los segmentos basales, mayor a derecha. Principalmente en el lóbulo superior izquierdo han aparecido nódulos de diferentes tamaños, de hasta 13 mm de diámetro, algunos con áreas de menor densidad en su espesor. Derrame pleural derecho leve. Grandes vasos y corazón sin cambios. Linfonodos hiliares y mediastínicos de tamaño normal. Sonda enteral avanzada al abdomen.
IMPRESIÓN DIAGNÓSTICA: Foco de condensación pulmonar bilateral y nódulos pulmonares con aspecto de un compromiso infeccioso. Discreto derrame pleural derecho.